Informe de TC de tórax

Hallazgos:
El nódulo sólido del segmento ápico-posterior del lóbulo superior izquierdo que apareció en TAC previo no ha variado de tamaño (3 mm). Estructuras vasculares mediastínicas de trayecto y calibre normales. No se observan linfonodos mediastínicos aumentados de tamaño. Cámaras cardiacas de tamaño normal. No se observa derrame pleural.

Impresión:
Pequeño nódulo sólido de naturaleza indeterminada del lóbulo superior izquierdo estable en tamaño.